Tomografía computada de tórax
Hallazgos: Tráquea y bronquios principales permeables. Opacidades reticulares intralobulillares de predominio periférico con algunas zonas de bronquiolectasias y formación de microquistes, con mayor representación en ambas bases pulmonares y lóbulo superior izquierdo. Imágenes en vidrio esmerilado difuso, de aspecto inespecífico. No se identifica focos de condensación ni derrame pleural. Corazón aumentado de tamaño. No se observa derrame pericárdico. Aorta y grandes vasos permeables. Linfonodos mediastínicos de tamaño conservado. Catéter venoso central ingresando por vena yugular interna derecha con su extremo distal en vena cava superior.
Impresión: Los hallazgos descritos en el parénquima pulmonar impresionan corresponder a fibrosis pulmonar.